Informe de TC de tórax

Descripción de hallazgos:
Se obtiene contraste adecuado de la arteria pulmonar y sus ramas. No se observa defecto de llene sugerente de trombo. Tronco de arteria pulmonar de calibre normal. El lóbulo tiroideo derecho se observa aumentado de volumen y se insinúa en mediastino superior. Comprime en forma importante la tráquea la que alcanza un diámetro mínimo de 4 mm de diámetro transverso en la región cervicotorácica, en una extensión de aproximadamente 16 mm. Las estructuras vasculares mediastínicas no presentan alteraciones, salvo un discreto desplazamiento del tronco arterial braquiocefálico derecho por la glándula tiroidea aumentada de volumen. No se observan linfonodos mediastínicos aumentados de tamaño. Escasas placas calcificadas en las paredes aórticas. Cámaras cardíacas de tamaño normal. No se observa derrame pleural.

Impresión:
No se observa tromboembolismo pulmonar. Bocio intra torácico, con estenosis secundaria de la tráquea en su segmento cervicotoracico, . Ateromatosis cálcica aórtica.